DESCRIPCIÓN DE HALLAZGOS: Adecuada opacificación de arterias pulmonares. Se identifican defectos intraluminales sugerentes de tromboembolismo pulmonar a nivel de arterias segmentarias basal lateral y posterior del lóbulo inferior derecho y basal lateral del lóbulo inferior izquierdo, asociado a dilatación de arterias comprometidas. Árbol tráqueo-bronquial principal permeable. Pulmones hipoinsuflados. Nódulo calcificado, de aspecto benigno en segmento medial del lóbulo medio. Condensación pulmonar mal definida con áreas de vidrio esmerilado adyacente en periferia de la base de lóbulos inferiores, mayor a derecha, en segmentos arteriales comprometidos, que pudiera corresponder a hemorragia o infarto pulmonar. Leve derrame pleural a derecha. No se observa linfonodos mediastínicos aumentados de tamaño. Grandes vasos mediastínicos de trayecto y calibre normal. Tronco de arteria pulmonar dentro de limites normales Corazón de tamaño normal, con adecuada relación entre sus cámaras..
IMPRESIÓN DIAGNÓSTICA: TEP segmentario en lóbulos inferiores. Leve derrame pleural derecho